TOMOGRAFÍA COMPUTADA DE TÓRAX

HALLAZGOS:
Tubo de traqueostomía a 55 mm de la carina. Persiste opacidad alargada cavitada de 14 mm en el segmento apicoposterior de LSI, sin cambios significativos. Bronquiectasias, opacidades nodulares e imágenes de aspecto quístico en el lóbulo superior derecho, sin cambios. El tubo de drenaje pleural izquierdo se ha retirado aproximadamente 45 mm, su extremo distal persiste en la región posteromedial del espacio pleural del segmento superior del lóbulo inferior. Ha aumentado el neumotórax a derecha, no es evidente neumotórax a izquierda descrito en el estudio previo Persiste el derrame pleural derecho con componente intracisural, engrosamiento y realce pleural y signos de loculación, sin cambios significativos. Ha aumentado el derrame pleural con signos de loculación a izquierda, presenta engrosamiento y realce de las hojas pleurales y son evidentes algunas membranas y tabiques de la región posterobasal. Neumomediastino leve con aumento de atenuación del tejido adiposo, sin cambios. No ha variado significativamente la colección mediastínica anterior derecha, las colecciones periesofágicas y la colección posterior derecha. Leve aumento de la colección en relación a la aorta descendente, actualmente de 12 mm de grosor, se extiende hasta la crura diafragmática. Tubos de drenaje derechos, sin cambios de posición. Corazón de tamaño normal. Ha aparecido moderado derrame pericardico y realce de las hojas pericárdicas. No se observa linfonodos mediastínicos mayores a 10 mm. Catéter venoso central subclavio izquierdo con extremo distal en vena braquiocéfalica izquierda. Imagen hipodensa periférica adyacente al segmento distal del catéter de la vena innominada, sugerente de trombo. Escaso enfisema de partes blandas de la pared torácica a derecha. Esqueleto torácico sin lesiones traumáticas ni infiltrativas evidentes. Sonda enteral avanzada al estomago. Se ha hecho evidente una colección líquida con gas en las partes blandas profundas en las regiones axilar y subescapular izquierdas mal delimitada, cuyo lóculo de mayor tamaño mide aproximadamente 48 x 58 mm.

IMPRESIÓN DIAGNÓSTICA:
Empiema bilateral loculado, el izquierdo de mayor cuantía que en estudio previo. Neumotórax derecho moderado. Derrame pericardico moderado, de aspecto inflamatorio. Aparición de colecciones de partes blandas en región axilar y subescapular izquierdas. Trombosis venosa braquiocefálica izquierda. Resto sin variaciones significativas.